Tomografía computada de tórax
Hallazgos: Árbol tráqueo-bronquial principal permeable. Cambios cicatriciales pleuro-pulmonares en ambos ápices pulmonares, sin cambios. Bronquiectasias cilíndricas y bronquielectasias por tracción de distribución subpleural de predominio en los lóbulos inferiores, mayor a derecha, asociado a tenue retículo periférico. Se evidencia panal de distribución parcheada en ambos pulmones, sin cambios respecto a examen previo. Algunas opacidades en vidrio esmerilado en LM. No se identifican imágenes de condensación ni nódulos mayores de 3 mm. Superficies pleurales y pericardio sin alteraciones. Corazón de tamaño normal. Grandes vasos mediastínicos de trayecto y calibre conservados. Ateromatosis cálcica en el arco aórtico, aorta descendente y vasos supraaórticos. No se identifican linfonodos mediastínicos ni axilares aumentados de tamaño. Esqueleto torácico sin lesiones traumáticas ni infiltrativas. Cambios degenerativos de columna dorsal.
Impresión: Enfermedad pulmonar difusa con patrón de UIP, estable. Ateromatosis aórtica y de vasos supraaórticos.